Tomografía computada de tórax

Hallazgos:
El aumento de volumen descrito en radiografía de tórax reciente corresponde a una masa de adenopatías confluentes que ocupa las regiones paratraqueal superior e inferior derechas. La masa descrita mide 5 cm de diámetro transverso y presenta una densidad tomográfica heterogénea ante la inyección de contraste. En la región subclavia derecha se observa otra adenopatía de 11 mm. Adenopatías paracardíacas anteriores de hasta 10 mm de diámetro. Adenopatía subcarinal de 13 mm de diámetro menor. Dilatación difusa del esófago torácico. Aorta y arteria pulmonar de calibre normal. Múltiples calcificaciones en arterias coronarias. Corazón de tamaño normal. No observo derrame pericárdico. No observo nódulos ni áreas de condensación en el pulmón, banda densa, de aspecto atelectásico basal izquierda. No observo derrame pleural. No se observa lesiones óseas.

Impresión:
Masa de adenopatías confluentes de ubicación paratraqueal derecha, plantea como primera posibilidad diagnóstica un síndrome linfoproliferativo. Poliadenopatías en la región subcarinal, paracardíaca y subclavia derecha. Dilatación del esófago en el contexto de su patología de base.